Descripción de hallazgos:
Árbol traqueo bronquial principal permeable. No se observan focos de condensación. Múltiples tenues y pequeñas opacidades centrolobulillares distribuidas en ambos campos pulmonares. Pequeña imagen aislada de enfisema en segmento superior del lóbulo inferior derecho. No se observa derrame pleural ni neumotórax. Grandes vasos mediastínicos de trayecto y calibre normales. Corazón de tamaño normal. No se observa derrame pericárdico. Linfonodos mediastínicos, el de mayor tamaño de 10 mm en ventana aortopulmonar. . Esqueleto torácico sin lesiones.

Impresión:
Tenues opacidades nodulares centrolobulillares bilaterales, compatibles con proceso inflamatorio centrado en la via aérea pequeña ¿neumonitis por hipersensibilidad? ¿bronquiolitis folicular?